Tomografía computada de tórax
Descripción de hallazgos: Árbol tráqueo-bronquial principal permeable. Grandes vasos mediastínicos de trayecto y calibre normal. Aorta elongada con calcificaciones parietales. Pulmones bien insuflados, sin sombras de condensación. Nódulos de 2mm en segmento superior de lóbulo inferior derecho, de 4.7 mm en segmento basal lateral del lóbulo inferior derecho y de 3 mm en segmento ápico posterior lóbulo superior izquierdo. No se observa derrame pleural. No se observa linfonodos mediastínicos aumentados de tamaño. Corazón de tamaño normal. Imagen sugerente de pequeño divertículo en esófago proximal. Nódulos hipodensos tiroideos bilaterales. Fracturas costales antiguas del 6° al 8° arco posterior derecho.
Impresión: Nódulos pulmonares de naturaleza indeterminada. Nódulos hipodensos tiroideos bilaterales. Divertículo esofágico proximal.